Tomografía computada de tórax
Descripción de hallazgos: Examen técnicamente adecuado, con buena opacificación de la arteria pulmonar y sus ramas. No se observan defectos de llene en el árbol arterial pulmonar compatibles con trombos. Tronco de la arteria pulmonar de 24 mm de diámetro. Cámaras cardiacas de tamaño conservado, con relación VD/VI < 1. Grandes vasos mediastínicos sin alteraciones. Mínima ateromatosis aórtica. No se observan linfonodos mediastínicos aumentados de tamaño. Mínimo derrame pleural a derecha y leve a izquierda, de menor cuantía. Pericardio sin alteraciones. Árbol traqueo-bronquial principal permeable. Mayor cuantía de las áreas de vidrio esmerilado periféricas del segmento anterior del lóbulo superior derecho y del lóbulo superior izquierdo en estas últimas de menor cuantía. Banda atelectásica lingular, sin cambios. Atelectasias pasivas bibasales. Esqueleto torácico sin lesiones, espondilosis dorsal.
Impresión diagnóstica: Examen sin evidencia de tromboembolismo pulmonar. Áreas en vidrio esmerilado de los lóbulos superiores, de mayor cuantía a derecha, que pueden tener un origen inflamatorio. Mínimo derrame pleural derecho leve izquierda, de menor cuantía. Resto del estudio sin nuevos hallazgos que consignar.